TC de tórax
Hallazgos: Árbol tráqueo-bronquial principal permeable. Aumento de grosor de las paredes bronquiales en el lóbulo inferior izquierdo. No se observa imágenes de condensación. Atelectasias subsegmentarias en los lóbulos inferiores. Nódulo de 2 mm en segmento basal lateral del lóbulo inferior derecho. No se observa derrame pleural. Grandes vasos mediastínicos de trayecto y calibre normales, con placas de ateroma calcificadas en aorta y troncos supraaórticos. No se observa linfonodos mediastínicos aumentados de tamaño. Corazón de tamaño normal.
Impresión diagnóstica: Nódulo pulmonar derecho de naturaleza indeterminada. Aumento de grosor de las paredes bronquiales del lóbulo inferior izquierdo. Ateromatosis cálcica de aorta y troncos supraaórticos.